TOMOGRAFÍA COMPUTADA DE TÓRAX

DESCRIPCIÓN DE HALLAZGOS:
La aorta torácica es de calibre normal, presentando un diámetro de 3,2 cm en la porción ascendente y 3,1 cm. en la porción descendente, no se observa alteraciones parietales ni flap de disección, tampoco áreas de dilatación. En el tercio distal de la aorta descendente se observa un anillo radioopaco de refuerzo, marcando la anastomosis de prótesis aórtica hacia distal la prótesis vascular se observa permeable, algo tortuosa con una imagen de plegadura cercana a la unión torazo-abdominal y rodeada de un aumento de partes blandas con calcificaciones, de aspecto postquirúrgico. De este segmento nace un by pass que se encuentra permeable en su anastomosis y segmento proximal. La arteria pulmonar permeable, de calibre normal. Corazón de tamaño normal. Derrame pericárdico laminar. No hay adenopatías mediastínicas. En el parénquima pulmonar se observa una banda de aspecto atelectásico lingular. No observo derrame pleural.

IMPRESIÓN DIAGNÓSTICA:
Control de disección aórtica operada. No observo alteraciones parietales ni del calibre aórtico en el segmento torácico. Prótesis vascular permeable.